Tomografía computada de tórax

Hallazgos:
Árbol traqueo-bronquial principal permeable. Pulmones adecuadamente insuflados, sin imágenes de condensación ni nódulos mayores de 5 mm de diámetro. Leve retículo subpleural asociado a opacidades en vidrio esmerilado en ambas bases pulmonares en supino, el cual desaparece en la posición prona confirmándose su causa posicional. Calcificación ovalada de 13 mm de diámetro en el segmento anterior del lóbulo superior. No se identifica derrame pleural ni pericárdico. Corazón de tamaño normal. Grandes vasos mediastínicos de trayecto y calibre normales. Tronco de la arteria pulmonar de 26 mm de diámetro. No se observan linfonodos mediastínicos aumentados de tamaño. Esqueleto torácico sin lesiones traumáticas ni destructivas. En las porciones visibles del abdomen destaca esteatosis hepática difusa.

Impresión:
Examen sin hallazgos sugerentes de neumonía. Esteatosis hepática difusa.